Tomografía computada de tórax

Descripción de hallazgos:
Árbol tráqueo-bronquial principal permeable, con secreciones a nivel de tráquea y bronquios principales. Engrosamiento de paredes bronquiales, asociado a algunas bronquiectasias cilíndricas bilaterales. Opacidad nodular focal en el segmento basal lateral del lóbulo inferior derecho, de 13 mm, sin cambios significativos. Nódulos opacidades nodulares bilaterales calcificadas, sin cambios con respecto a estudio previo, benignos. Pequeñas áreas de retículo de basal bilateral, sin cambios con respecto a estudio previo. Leve enfisema centrolobulillar y paraseptal. Superficie pleural y pericardio sin alteraciones. Corazón de tamaño normal. Calcificaciones en arterias coronarias. Vasos mediastínicos de trayecto y calibre normal. Tronco de la arteria pulmonar mide 26 mm. Placas de ateroma calcificadas parietales aórticas. No observo linfonodos mediastínicos mayores a 10 mm. Esqueleto torácico sin lesiones traumáticas ni destructivas. Pequeña hernia hiatal por deslizamiento. Múltiples imágenes quísticas hepáticas, sin cambios con respecto a estudio previo.

Impresión diagnóstica:
Nódulos pulmonares sin cambios con respecto a estudio previo. Leve enfisema pulmonar. Bronquiectasias bilaterales. Ateromatosis aortocoronaria. Hernia hiatal.